TC DE TÓRAX

HALLAZGOS:
Traquea y bronquios permeables, de calibre normal. Pulmones hipoinsuflados. Leve derrame pleural izquierdo. Atelectasias basales bilaterales mayor a izquierda. Grandes vasos del mediastino de trayecto y calibre normal. Corazón aumentado de tamaño. Pericardio sin alteraciones. Linfonodos hiliares y mediastínicos de tamaño normal. Vía venosa con extremo en vena cava superior. Sonda enteral avanzada al abdomen. No se observan lesiones óseas.

IMPRESIÓN:
Leve derrame pleural izquierdo. Atelectasias basales. Cardiomegalia.